Hallazgos:
Árbol traqueo-bronquial principal permeable. Pulmones sin imágenes de condensación ni nódulos sospechosos. Pequeños nódulos de 3 mm en segmento apicoposterior de lóbulo superior izquierdo (imagen 17, 22 y 78) No se observa derrame pleural. Corazón de tamaño normal. No se observa derrame pericárdico. Grandes vasos mediastínicos de trayecto y calibre normales. No se observan linfonodos mediastínicos aumentados de tamaño. Esqueleto torácico sin lesiones infiltrativas. Espondilosis multisegmentaria. Calcificaciones mamarias bilaterales y nódulo calcificado de 13 mm derecho.

Impresión:
Nódulos pulmonares izquierdos de naturaleza indeterminada.